TC DE TÓRAX

HALLAZGOS:
Arbol tráqueo-bronquial permeable. El nódulo pulmonar del segmento superior del lóbulo inferior izquierdo impresiona de similar tamaño , pero de menor densidad que en examen previo (imagen 66). No se observan otros nódulos o focos de condensación. Grandes vasos del mediastino y corazón sin cambios. Superficies pleurales y pericardio sin alteraciones. Arteria pulmonar mide 25 mm. No se observan linfonodos mediastínicos aumentados de tamaño. Esqueleto torácico sin lesiones.

IMPRESIÓN DIAGNÓSTICA:
Pequeño nódulo pulmonar izquierdo , de similar tamaño y en menor densidad que en estudio previo.